INFORME DE TC DE TÓRAX
DESCRIPCIÓN DE HALLAZGOS: Árbol traqueo-bronquial permeable. Se observa atelectasia del LMD, sin causa obstructiva evidente, asociada a la presencia de dilatación bronquial y cuatro broncolitos de hasta 4 mm de diámetro mayor. Pequeña atelectasia subsegmentaria del segmento superior del LSI. Resto de los pulmones adecuadamente insuflados, sin imágenes de condensación ni nódulos mayores a 3 mm. Se aprecia engrosamiento inespecífico del intersticio peribroncovascular en forma bilateral y simétrico, algo mas acentuado en las bases. Quiste enfisematoso en el lóbulo superior derecho. Pequeña calcificación en el aspecto postero-superior subpleural derecho de 3 mm. Resto de las superficies pleurales y pericardio sin alteraciones. Corazón de tamaño normal. Grandes vasos mediastínicos de trayecto normal. Ateromatosis calcificada aórtica y de arterias coronarias. Se observa aumento del numero de linfonodos, de hasta 9 mm, en el grupo cervical VI a izquierda, inespecificos. No se observan linfonodos mediastínicos aumentados de tamaño. Incidentalmente se aprecian lesiones costales de borde esclerótico de aspecto no agresivo. HALLAZGOS: Atelectasia del LMD de aspecto cicatricial, asociada a la presencia de broncolitos. Atelectasia subsegmentaria del segmento superior del LSI. Aterosclerosis aórtica y coronaria.